Descripción de hallazgos:
Árbol traqueo bronquial principal permeable. No se observan imágenes de condensación ni nódulos mayores a 4 mm. Enfisema centrolobulillar y paraseptal leve en lóbulos superiores, sin cambios respecto a exámenes previos. Superficies pleurales y pericardio sin alteraciones. Corazón de tamaño normal. Grandes vasos mediastínicos de calibre y trayecto normal. Ateromatosis cálcica de la aorta. Reservorio de quimioterapia en región subclavicular izquierda con extremo distal del catéter en vena cava superior. No se observan Linfonodos mediastínicos aumentados de tamaño. Hemangioma de vértebra T9 sin cambios respecto a exámenes previos.

Impresión diagnóstica:
Examen sin evidencias de diseminación de su enfermedad de base. Leve enfisema pulmonar. Ateromatosis aórtica.